INFORME DE TC DE TÓRAX

HALLAZGOS:
Árbol traqueo-bronquial principal permeable. Pulmones adecuadamente insuflados, sin imágenes de condensación. Nódulo de 5 mm en el segmento basal posterior del lóbulo inferior derecho (imagen 221). No se observan otros nódulos. Trazas de enfisema centrolobulillar. Superficies pleurales y pericardio sin alteraciones. Corazón de tamaño normal. Grandes vasos mediastínicos de trayecto y calibre normales. Placas ateromatosas aórticas, coronarias y de vasos supraaórticos. No se observa linfonodos mediastínicos aumentados de tamaño. Esqueleto torácico sin evidencia lesiones traumáticas ni destructivas.

IMPRESIÓN:
Nódulo pulmonar en lóbulo inferior derecho, de carácter indeterminado. Mínima enfisema pulmonar. Ateromatosis aórtica, coronaria y de vasos supraaórticos.